INFORME DE TC DE TÓRAX

HALLAZGOS:
Tráquea y bronquios principales permeables. Grandes vasos de calibre y trayecto normales. Disminución de tamaño de las adenopatías mediastínicas anteriores, antes medían 2,5 x 10 cm, actualmente miden 2,2 x 1,1 cm, no observándose otras adenopatías mediastínicas, ni axilares. Persiste aumento de tamaño del timo. Pulmones adecuadamente insuflados. No se observan condensaciones. No se observa derrame pleural. Corazón de tamaño normal.

IMPRESIÓN:
Disminución de tamaño de las adenopatías mediastínicas. Persiste aumento de tamaño del timo.